Tomografía computada de tórax
Hallazgos: Vía aérea principal permeable. No se observa focos de condensación. Persisten los nódulos y micronódulos pulmonares bilaterales, con distribución peri-linfática, predominando en los lóbulos superiores, sin variaciones significativas respecto a estudio previo. El nódulo de mayor tamaño mide 8 mm. y se ubica en el lóbulo inferior izquierdo Mínimo enfisema centro-lobulillar . No se observa derrame pleural. Grandes vasos mediastínicos de calibre conservado. Corazón de tamaño normal. Linfonodos supraclaviculares bilaterales, pre-vasculares, subaórticos, para-traqueales superiores e inferiores, subcarinales, peri-esofágicos e hiliares bilaterales aumentados de tamaño, sin cambios, los de mayor tamaño en la región subcarinal de hasta 19 mm.
Impresión diagnóstica: Compromiso nodular y micronodular pulmonar bilateral asociado a adenopatías supraclaviculares, mediastínicas e hiliares bilaterales sin variaciones respecto a estudio previo . Los hallazgos son compatibles con Sarcoidosis . El antecedente laboral hace plantear como diagnóstico diferencial una Beriliosis. Mínimo enfisema pulmonar.